Tomografía computada de tórax
Hallazgos: Vía aérea principal permeable. Tubo traqueal con extremo distal a 40 mm de la carina. Focos de condensación que comprometen el segmento posterior del lóbulo superior derecho y los segmentos superiores y basales posteriores y basales laterales de los lóbulos inferiores; rodeando las condensaciones, se observa nódulos centrolobulillares, algunos con morfología en "árbol en brote", así como en el segmento apicoposterior del lóbulo superior izquierdo. No se observaba derrame pleural. Grandes vasos mediastínicos de calibre normal. Corazón de tamaño normal, no se observa derrame pericárdico. No se observaron adenopatías. Sin lesiones óseas de carácter agresivo.
Impresión: Neumonía multifocal, con patrón atípico para Covid 19, considerar aspiración.